Informe de TC de tórax
Hallazgos: Árbol traqueobronquial principal permeable. No se observan focon de condensación. Resolución de las opacidades en vidrio esmerilado y de las imágenes nodulares subpleurales descritas previamente. No se identifican nódulos sospechosos. Fina banda atelectásica basal izquierda. No se observa derrame pleural ni pericárdico. Corazón de tamaño normal. Grandes vasos mediastínicos de calibre conservado. Pequeñas placas parietales calcificadas en arterias subclavia y vertebral izquierdas. No se observan linfonodos mediastínicos mayores de 10 mm. Esqueleto torácico sin lesiones óseas destructivas.
Impresión diagnóstica: Resolución de las opacidades en vidrio esmerilado y nodulares bilaterales. Mínima ateromatosis de vasos supraaórticos.